TC de tórax

Hallazgos:
Tráquea y bronquios principales permeables. Pulmones adecuadamente insuflados, sin focos de condensación. No se identifica nódulos pulmonares mayores a 4 mm. Pleura y pericardio sin alteraciones. Leve cardiomegalia. Grandes vasos mediastínicos de calibre y trayecto normales. No se observa linfonodos mediastínicos ni hiliares mayores a 10 mm. Esqueleto torácico sin lesiones óseas traumáticas ni destructivas. Lesión nodular levemente hiperdensa en el tejido celular subcutáneo preesternal, mide 22 mm y presenta escaso contenido adiposo y una pequeña calcificación periférica. Hígado disminuido de tamaño, de contornos nodulares y bordes romos, con tres lesiones nodulares hepáticas hipervasculares en el segmento V de hasta 24 mm. Presencia de cortocircuitos porto-sistémicos espleno-renales y perigástricos.

Impresión:
Control de hepatocarcinoma tratado, sin evidencia de diseminación intratorácica. Daño hepático crónico asociado a hipertensión portal, con lesiones focales hepáticas que pueden corresponder a focos de hepatocarcinoma. Leve cardiomegalia. Nódulo subcutáneo preesternal. Se sugiere complementar estudio con ecografía de partes blandas.